Informe de TC de tórax

Hallazgos:
Tráquea y bronquios principales permeables. Enfisema pulmonar de carácter leve, distribución preferente paraseptal con predominio en lóbulos superiores. Tenues opacidades centrolobulillares en lóbulos superiores. Nódulo parcialmente calcificado, de aspecto residual en lóbulo superior derecho de 4 m (imagen 72), ganglio calcificado en el hilio pulmonar derecho en este mismo contexto. Nódulo densamente calcificado en lóbulo inferior izquierdo (imagen 129). Pequeñas imágenes de impactación mucosa bronquial. No se demostró adenopatías mediastínicas. Aorta torácica de calibre normal, presentando placas parcialmente calcificadas en el arco y segmento descendente, de superficie lisa. Arteria pulmonar de calibre normal. Corazón de tamaño conservado, Superficies pleurales, pericardio sin alteraciones. No se demostró lesiones óseas destructivas.

Impresión diagnóstica:
Sin evidencia de diseminación torácica de primario conocido. Ateromatosis aórtica. Leve enfisema asociado a bronquiolitis respiratoria, entidades vinculadas al hábito tabáquico.